Hallazgos: Árbol tráqueo-bronquial principal de calibre normal. Pulmones bien insuflados, sin imágenes de condensación. Nódulos sólidos de 2 mm en el segmento ápicoposterior del LSI (1), en el segmento superior del LID (2), del segmento superior del LII. Nódulo de 3 mm del segmento superior del LII. No se observa derrame pleural. No se observa linfonodos mediastínicos aumentados de tamaño. Grandes vasos mediastínicos de trayecto y calibre normal. Calcificaciones parietales leves de la aorta y de la arterias coronarias. Corazón de tamaño normal.
Impresión: Pequeños nódulos pulmonares de naturaleza indeterminada, eventualmente controlar con TC en un año. Ateromatosis de la aorta y de las arterias coronarias.